Tomografía computada de tórax
Antecedentes clínicos: Sepsis foco no precisado.
Hallazgos: Examen limitado por adquisición en espiración y por artefacto de movimiento respiratorio. Vía aérea principal permeable, con algunas secreciones en la tráquea. No se observa focos de condensación ni nódulos sospechosos. No se observa derrame pleural. Grandes vasos mediastínicos de calibre conservado. Corazón de tamaño normal. No se observa linfonodos mediastínicos mayores de 10 mm. Linfonodo hiliar derecho de 11 mm, inespecífico. Leve aumento de tamaño difuso de la glándula tiroides. Esqueleto torácico sin lesiones infiltrativas.
Impresión: Leve bocio.